Tomografía computada de tórax
Hallazgos: Árbol traqueo bronquial principal permeable. Mínimo enfisema centro - lobulillar apical bilateral. No se observan imágenes de condensación ni nódulos sospechosos. Superficies pleurales y pericardio sin alteraciones. Corazón de tamaño normal. Calcificaciones parietales en porción distal de aorta ascendente, arco aórtico, aorta descendente, tronco braquiocefálico derecho y arterias coronarias. La aorta mide 31 mm a nivel del anillo valvular, 41 mm en su porción sinusal, 39 mm en la unión sino-tubular y 44 mm en aorta ascendente proximal. Severa calcificación del anillo mitral. El tronco de la arteria pulmonar mide 26 mm. No se observan linfonodos mediastínicos aumentados de tamaño. Cambios degenerativos en columna cervical.
Impresión: Dilatación de aorta ascendente y ateromatosis cálcica aortocoronaria según lo descrito. Signos de valvulopatía mitral. Mínimo enfisema pulmonar.